TC de tórax
Descripción de hallazgos: Secreciones en bronquio fuente derecho. Ha disminuido de extensión el foco de condensación basal izquierdo descrito en examen previo, persistiendo con densidad heterogénea. No es evidente el foco de condensación basal derecho. Atelectasias subsegmentarias bibasales. Disminución del derrame pleural izquierdo, actualmente tabicado, con algunos lóculos en base y ápice de hasta 20 mm de espesor. Se han retirado los tubos de drenaje pleural. Mínimo neumotórax residual, de menor cuantía que en examen previo. Vasos mediastínicos y corazón sin variaciones. Cateter venoso central yugular derecho con extremo distal ubicado en vena cava superior, sin cambios. Dos sondas enterales con extremo distal infradiafragmático. No se observan lesiones óseas traumáticas ni destructivas en el esqueleto toráxico.
Impresión: Disminución de extensión de focos de condensación basal izquierdo. Menor extensión del derrame pleural izquierdo, con pequeños lóculos en base y ápice. Resto del examen sin cambios significativos respecto al previo.